Hallazgos:
Examen técnicamente limitado por artefacto de movimiento respiratorio. Adecuada opacificación de la arteria pulmonar y sus ramas. No se observan defectos de llene en el árbol arterial pulmonar compatibles con trombos. Tronco de la arteria pulmonar de 25 mm de diámetro. Cardiomegalia. Cámaras cardiacas de tamaño conservado, con relación VD/VI < 1. Se observa reflujo de contraste a través de las venas suprahepáticas lo cual podría indicar insuficiencia tricuspídea. Grandes vasos mediastínicos sin alteraciones. Ateromatosis aórtica. Adenopatía paratraqueal inferior derecha de hasta 15 mm en el eje corto. Derrame pleural bilateral de leve cuantía. No se observa derrame pericárdico. Árbol traqueo-bronquial principal permeable. Pulmones hipoinsuflados, con tenue engrosamiento tal interlobulillar bilateral más prominente hacia la base. No se observan focos de condensación ni nódulos sospechosos. Esqueleto torácico sin lesiones. Pequeña hernia hiatal, signos de complicación

Impresión:
Examen negativo para TEP. Signos de congestión pulmonar. Adenopatía paratraqueal inferior derecha de aspecto inespecífico.